Informe de TC de tórax

Descripción de hallazgos:
Árbol tráqueo-bronquial principal permeable. Tubo endotraqueal con su extremo distal aproximadamente a 14 mm de la carina. Sonda nasogástrica avanzada al abdomen. Grandes vasos mediastínicos de trayecto y calibre normal. Derrame pleural bilateral, con predominio derecho. Atelectasia y condensación completa del lóbulo inferior derecho y segmento posterior del lóbulo superior. Condensación leve y atelectasia en el lóbulo inferior izquierdo. Adenopatía paracardiaca de 3.3 cm de diámetro. Corazón de tamaño normal. Espondilosis dorsal. Nódulos en la superficie diafragmática derecha. Hernia hiatal con leve cantidad de líquido y un nódulo sólido de 13 mm.

Impresión:
Leve derrame pleural bilateral. Condensación y atelectasias bilaterales mayores a derecha. Adenopatía paracardiaca. Hernia hiatal.